Informe de TC de tórax

Hallazgos:
Ascenso del hemidiafragma izquierdo. Tráquea y bronquios principales permeables, persistiendo el engrosamiento difuso de las paredes bronquiales y aumento del diámetro traqueal, sin cambios. Persiste el compromiso del lóbulo medio y la masa pulmonar lingular, la que actualmente mide 41 x 46 mm (previamente 36 x 41 mm). También han aumentado en número y tamaño los nódulos pulmonares adyacentes a la masa principal de la língula, a modo de ejemplo, uno de ellos aumentó de 21 mm a 26 mm (imagen 177). El nódulo pulmonar sólido del LSD (imagen 82) también ha aumentado de tamaño, mide 9 mm (previamente 7 mm). La masa mediastínica asociada a conglomerados adenopáticos en el mediastino anterior también ha aumentado de tamaño, mide actualmente 96 mm de diámetro principal (previamente 83 mm), oblitera casi completamente la arteria pulmonar izquierda y la vena pulmonar superior izquierda, asociándose a mayor compromiso estenosante de los bronquios segmentarios, los que se encuentran sin embargo permeables. La masa también contacta ampliamente el esófago y el pericardio, con aparición de leve derrame pericárdico. A la compresión y signos de trombosis crónica superior se ha agregado una imagen hipodensa marginal en vena cava superior, sugerente de un nuevo trombo. Aorta, troncos supraaórticos y restantes grandes vasos mediastínicos permeables con algunas placas ateromatosas. Extenso enfisema pulmonar sin variaciones. Progresión del derrame pleural bilateral, siendo actualmente moderado. Esqueleto torácico sin lesiones infiltrativas evidentes.

Impresión:
Progresión del extenso compromiso neoplásico pulmonar y mediastínico, según lo descrito. Derrame pleural bilateral moderado. Leve derrame pericárdico. Trombosis yugular y subclavia izquierda y del tronco innominado y de vena cava superior. Resto del estudio sin cambios significativos.